Hallazgos: Vía aérea principal permeable. No se observan imágenes de condensación. Fenómenos atelectásicos en los lóbulos inferiores. Algunos nódulos pulmonares bilaterales, el mayor de ellos subpleural en el segmento lateral del lóbulo medio de 4 mm. No se observa derrame pleural ni neumotórax. Grandes vasos mediastínicos de calibre conservado. Corazón de tamaño normal. La pared del apex se observa adelgazada con hipodensidad subendocardica compatible con infarto antiguo y pequeño aneurisma en la punta de 1 cm de diámetro. Linfonodos mediastínicos e hiliares de tamaño normal.
Impresión diagnóstica: Nódulos pulmonares bilaterales de naturaleza indeterminada. Secuela de infarto del apex VI con pequeño aneurisma sacular